Informe de TC de tórax
Antecedentes clínicos de silicosis en control. Se dispone de tomografía computada previa del 1 de febrero del 2018 para comparar. Hallazgos. Persiste tejido hipodenso parcialmente calcificado que compromete ambos hilios pulmonares, región subcarinal y subaórtico determinando estenosis de estrucuras bronquiales y vasculares (arterias y venas). El compromiso estenosante ha aumentado, apreciandose actualmente oclusión completa de ambas venas pulmonares superiores. Esto coincide con aumento del compromiso del intersticio axial y septal y aumento de la atenuación en vidrio esmerilado en el lóbulo superior derecho. Escasas densidades micronodulares. Persisten múltiples pequeñas adenopatías parcialmente calcificadas en mediastino sin variación. Se ha agregado además a atelectasia subsegmentaria en segmento medial del lóbulo medio. Persiste atelectasia subsegmentaria lingular. Corazón de tamaño conservado. Arteria pulmonar de 27 mm, de calibre normal. Persiste ateromatosis aortocoronaria sin cambios. Tronco vasculares supraaórticos sin variación. Dilatación del sistema excretor renal izquierdo sin cambios.
Impresión: Engrosamiento intersticial y peribroncovascular en lóbulo superior derecho, compatible con congestión venosa localizada secundaria a oclusión vascular por fibrosis mediastínica y de ambos hilios pulmonares, lo que ha progresado con respecto a examen previo. Compromiso atelectásico subsegmentario en lóbulo medio no visible en estudio previo.